TC de tórax

Hallazgos:
Árbol tráqueo-bronquial principal permeable. No se observa focos de condensación, ni nódulos pulmonares sospechosos. Atelectasias subsegmentarias basales sin cambios No se observa derrame pleural izquierdo. Corazón de tamaño normal. Calcificaciones en el plano valvular aórtico. No se observa derrame pericárdico. Grandes vasos mediastínicos de calibre y trayecto conservado. Ateromatosis cálcica de vasos supraaórticos y aortocoronaria. No se observa linfonodos mediastínicos aumentados de tamaño y hiliares aumentadas de tamaño. El esqueleto óseo torácico no muestra lesiones traumáticas ni destructivas. Hernia hiatal por deslizamiento

Impresión diagnóstica:
Atelectasias subsegmentarias basales bilaterales. Resto de estudio sin cambios significativos.